TC de tórax
Hallazgos: Vía aérea principal permeable. No se observa focos de condensación. Pequeño nódulo pulmonar sólido de 3 mm en el segmento apical del lóbulo superior derecho, sin cambios (imagen 33). No han aparecido otros nódulos. No se observa derrame pleural. Grandes vasos del mediastino permeables y de calibre conservado. Reservorio en región pectoral izquierda, con extremo distal de catéter en vena cava superior. Corazón de tamaño normal, no se observa derrame. No se observa adenopatías. No se observa lesiones óseas destructivas.
Impresión diagnóstica: Pequeño nódulo pulmonar de lóbulo superior derecho, de naturaleza indeterminada, sin cambios.